Informe de TC de tórax
Descripción de hallazgos: Árbol traqueo-bronquial principal permeable. No se observa focos de condensación ni nódulos sospechosos. Atelectasias subsegmentarias en segmentos lingular inferior y medial del lóbulo medio asociado leve dilatación bronquial. Superficies pleurales y pericárdica sin alteraciones. Corazón de tamaño normal. Pequeña calcificación en porción sinusal aórtica. Grandes vasos mediastínicos de trayecto y calibre normal. El tronco de la arteria pulmonar mide 22 mm. No se observan linfonodos mediastínicos mayores de 10 mm. En el esqueleto torácico no se aprecian lesiones traumáticas ni destructivas evidentes. Hemangioma en cuerpo vertebral de T7.
Impresión: Examen sin signos de diseminación torácica.